Hallazgos: Aorta torácica de calibre y trayecto conservados en todos sus segmentos. La aorta ascendente mide 25 mm y la aorta descendente 21 mm, No se observan flaps de disección, hematomas murales o úlceras penetrantes. No se observan defectos de llene en el árbol arterial pulmonar compatibles con trombos. Tronco de la arteria pulmonar de 25 mm de diámetro. Cámaras cardiacas de tamaño conservado, con relación VD/VI < 1. Árbol traqueo-bronquial principal permeable. Pequeño nódulo pulmonar del segmento medial del lóbulo medio de 3 mm. Se observa pequeño nódulo subpleural del lóbulo medio de 4 mm adosado a cisura mayor. Superficies pleurales y pericardio sin alteraciones. No se observan linfonodos mediastínicos aumentados de tamaño. Esqueleto torácico sin lesiones traumáticas ni infiltrativas evidentes. Nódulo tiroídeo izquierdo de 24 mm, con calcificaciones periféricas en cáscara de huevo. Vesícula normalmente distendida, de pared fina, con pequeñas imagenes densas compatibles con cálculos.
Impresión diagnóstica: Estudio angiografico de aorta toracica sin hallazgos significativos. Pequeños nodulos pulmonares derechos, inespecíficos. Nódulo tiroídeo izquierdo. Colelitiasis.